Informe de TC de tórax
Descripción de hallazgos: Árbol tráqueo-bronquial principal permeable. No se observa imágenes de condensación. Opacidad hipo ventilatoria basal posterior bilateral que se revierte al adquirir en prono. Nódulo de 2 mm en lóbulo superior izquierdo (imagen 115). Nódulo de 4 mm en lóbulo inferior izquierdo (imagen 240). Los nódulos descritos no han variado, y no se observan nuevos nódulos Pleura sin alteraciones. Corazón de tamaño normal. Pericardio sin alteraciones. Grandes vasos mediastínicos de trayecto y calibre normal. No se observa linfonodos mediastínicos aumentados de tamaño. No se observa lesiones óseas infiltrativas,
Impresión: Nódulos pulmonares, sin variación.